Informe de TC de tórax

Descripción de hallazgos:
Árbol tráqueo-bronquial principal permeable. No se observa imágenes de condensación. Múltiples nódulos pulmonares sólidos bilaterales, presentes en todos los segmentos pulmonares, de distribución aleatoria, el mayor de ellos en el segmento posterior del lóbulo superior derecho, de 12 mm de diámetro, varios presentan broncograma aéreo y que están rodeados de tenue vidrio esmerilado. Múltiples adenopatías con centro hipodenso de ubicación supraclavicular derecha, paratraqueales superiores derechas e inferiores bilaterales, subcarinales, paraaórticas, subaórticas, retrocrural derecha y en los hilios pulmonares, que a derecha comprimen la emergencia de la rama superior de la arteria pulmonar, la que alcanza un lumen de 1 mm de diámetro, recuperando su calibre a distal. El resto de los grandes vasos mediastínicos presentan trayecto y calibre normal. Las adenopatías supraclaviculares derechas comprimen la vena yugular interna. Nódulo sólido de 10 mm en el plano adiposo subcutáneo profundo preesternal derecho, posiblemente adenopatía. No se observa derrame pleural. Superficie pleural sin alteraciones. Se observa mínimo derrame pericárdico. Corazón de tamaño normal. Pequeño foco de adelgazamiento de la pared del VI inferolateral apical, posiblemente secuelar isquémico. No se observa lesiones óseas traumáticas ni destructivas. Pequeña hernia hiatal por deslizamiento.

Impresión:
Nódulos pulmonares bilaterales y adenopatías supraclaviculares derechas, mediastínicas e hiliares, de probable etiología metastásica. Hernia hiatal.